Informe de TC de tórax
Descripción de hallazgos: Pequeños nódulos pulmonares sin variaciones. No se observan otros nódulos, focos de condensación ni signos de compromiso intersticial. Superficies pleurales normales. Grandes vasos de calibre y configuración normal. Corazón de tamaño conservado. No se observan linfonodos hiliares o mediastínicos aumentados de tamaño.
Impresión diagnóstica: Nódulos pulmonares sin variaciones